TC de tórax

Hallazgos:
Tráquea y grandes bronquios permeables. Nódulo pulmonar periférico de 15 mm en lóbulo superior izquierdo (imagen 74) el que muestra amplia base pleural. Nefrectomizada izquierda. Atelectasia cicatricial parcial del segmento anterior del lóbulo superior derecho y del lóbulo medio. Corazón de tamaño normal, calcificación moderada de la válvula mitral y de la válvula aórtica. El tronco de arteria pulmonar tiene un calibre de 30 mm., al igual que la aorta ascendente. Defecto oclusivo de la rama para segmento superior del lóbulo inferior derecho compatible con tromboembolismo. Moderada calcificación de arterias coronarias. Trazas de enfisema. Las imágenes de abdomen superior muestran ausencia riñón izquierdo. No observo derrame pleural ni pericárdico.

Impresión diagnóstica:
Tromboembolismo pulmonar. Nódulo periférico de base pleural en lóbulo superior izquierdo, que en el contexto plantea diagnóstico diferencial entre infarto pulmonar en evolución, versus lesión neoplásica, se sugiere controlar. Atelectasia cicatricial parcial del lóbulo superior derecho y lóbulo medio. Ateromatosis aórtica y coronaria.